TC de tórax
Hallazgos: Árbol traqueo-bronquial principal permeable. Pulmones adecuadamente insuflados, sin imágenes de condensación. Nódulos sólidos de 5 mm en el segmento medial del lóbulo medio (imagen 152 y 167), de 3 y 4 mm en el segmento apical del lóbulo superior derecho (imagen 81, 84 y 115), de 2 mm en la língula (137) y otro de 4 mm en el segmento basal lateral del LII (imagen 227). Leve enfisema pulmonar. Superficies pleurales y pericardio sin alteraciones. Corazón de tamaño normal. Grandes vasos mediastínicos de trayecto y calibre normales. No se observa linfonodos mediastínicos aumentados de tamaño. Esqueleto torácico sin lesiones infiltrativas. Cambios degenerativos de la columna vertebral dorsal. Nódulo tiroideo derecho, hipodenso, de 9 mm.
Impresión diagnóstica: Pequeños nódulos pulmonares de naturaleza indeterminada. Leve enfisema pulmonar.